Tomografía computada de tórax
Descripción de hallazgos: Examen técnicamente adecuado, con buena opacificación de la arteria pulmonar y sus ramas. No se observan defectos de llene en el árbol arterial pulmonar compatibles con trombos. Tronco de la arteria pulmonar de 36 mm de diámetro. Relación VD/VI < 1. Grandes vasos mediastínicos sin alteraciones. Corazón de tamaño normal. No se observa derrame pericárdico. Linfonodos mediastínicos de tamaño conservado. Moderado derrame pleural bilateral. Árbol traqueo-bronquial principal permeable. Condensaciones con componente atelectásico en lóbulos inferiores. Opacidades centrilobulillares de predominio en lóbulos superiores, que pueden corresponder a bronquiolitis infecciosa o signos iniciales de edema pulmonar. Nódulo pulmonar de 4 mm en el segmento lateral del lóbulo medio. Esqueleto torácico sin alteraciones significativas.
Impresión: Examen sin evidencias de tromboembolismo pulmonar. Dilatación del tronco de la arteria pulmonar. Moderado derrame pleural bilateral. Condensaciones con componente atelectásico en lóbulos inferiores. Opacidades centrilobulillares de predominio en lóbulos superiores, que pueden corresponder a bronquiolitis infecciosa o signos iniciales de edema pulmonar. Nódulo pulmonar de naturaleza indeterminada.